TC de tórax
Hallazgos: Aorta torácica de trayecto tortuoso, con placas ateromatosas calcificadas Dilatación aneurismática de la aorta torácica que se extiende desde la aorta ascendente hacia a distal, prolongándose hasta la aorta abdominal infrarrenal. En la aorta descendente, se observa una saliente de perfil compatible con úlcera perforante. Dilatación aneurismática de la arteria innominada que alcanza un calibre de hasta 19 mm. Principales medidas de la aorta: Segmento Medida (mm) Anillo valvular aórtico 23 Porción sinusal 34 Unión sino-tubular 29 Aorta ascendente 46 Arco aórtico 42 Aorta descendente 53 Aorta infradiafragmática 35 Aorta a la altura del tronco celíaco 43 Aorta a la altura de las arterias renales 30 Aorta infrarrenal 26 Tronco de la arteria pulmonar de 32 mm de diámetro. Corazón aumentado de tamaño. Leve derrame pericárdico Linfonodos mediastínicos de tamaño normal. Leve derrame pleural bilateral. Árbol traqueo-bronquial principal permeable. No se observan imágenes de condensación ni nódulos sospechosos. Atelectasias subsegmentarias bibasales Cambios degenerativos de la columna dorsal.
Impresión: Dilatación aneurismática de la aorta torácica parcialmente trombosado. Ateromatosis aórtica. Saliente de perfil de la arteria aorta descendente compatible con úlcera perforante. Leve derrame pleural bilateral. Atelectasias subsegmentarias bibasales.